TC de tórax
Descripción de hallazgos: Examen técnicamente adecuado, con buena opacificación de la arteria pulmonar y sus ramas. Defecto de llene de ramas para el segmento basal anterior del lóbulo inferior derecho compatible con trombos. Tronco de la arteria pulmonar de 18 mm de diámetro. Cámaras cardiacas de tamaño conservado, con relación VD/VI < 1. Grandes vasos mediastínicos sin alteraciones evidentes. No se observan linfonodos mediastínicos aumentados de tamaño. Superficies pleurales y pericardio sin alteraciones. Árbol traqueo-bronquial principal permeable. No se observan imágenes de condensación ni nódulos. Esqueleto torácico sin lesiones.
Impresión: Hallazgos compatibles con tromboembolismo pulmonar de ramas para segmento basal anterior del lóbulo inferior derecho, según lo descrito.